Hallazgos:
La raíz aórtica es de calibre normal, con un flap de diseccion cronico en su interior, se observa dilatación de la unión sino-tubular hasta 6.9 cm. El tercio medio de la aorta ascendente corresponde a prótesis quirúrgica, el tercio distal también se encuentra dilatado, alcanzando un calibre de 6,7 cm. El arco aórtico presenta un calibre de 4 cm, troncos supra aórticos permeables. Cabe consignar que hay un by pass cuyo origen se encuentra en la arteria subclavia izquierda, el cual se encuentra ocluido. Arteria subclavia izquierda permeable. La aorta descendente presenta una imagen hipodensa parietal en “semi luna” parcialmente calcificada que debe corresponder a hematoma a nivel del falso lumen, trombosado, crónico, hay una dilatación fusiforme del tercio distal de la aorta descendente a nivel toráxico, donde alcanza un calibre de 5,5 cm, a nivel de la unión toraco-abdominal mide 5 cm de diámetro y la aorta abdominal aproximadamente 3,7 cm, sin dilataciones focalizadas. Tronco celíaco, arteria mesentérica superior nacen del lumen permeable, al igual que la vena mesentérica inferior, y son permeables, de buen calibre. La arteria renal derecha se ve permeable, la arteria renal izquierda presentan los dos tercios proximales moderadamente estenóticos, con buen llene con el medio de contraste hacia distal. Ambas arterias ilíacas permeables, extensa ateromatosis calcificada parietal. Arteria pulmonar de calibre normal. Tráquea y bronquios principales permeables. Se observa una masa pulmonar de 3 cm de diámetro mayor ubicada en el segmento anterior del lóbulo superior izquierdo, con un par de nódulos satélites menores de 7 mm. Nódulo pulmonar de 5 mm en segmento anterior del lóbulo superior derecho, y otro nódulo no calcificado, de 4 mm en segmento posterior de este mismo lóbulo, ya descritos en estudio previo. Adenopatía de 2 cm. Leve enfisema pulmonar centro lobulillar biapical. En el hígado se visualiza múltiples lesiones hipodensas, de alrededor de 10 mm cada una, vena porta y supra hepáticas permeables. Vía biliar de calibre normal. No se visualiza la vesícula. Páncreas de forma y tamaño normal, con una lesión de aspecto quístico a nivel de la cola pancreática, de 14 mm. Bazo de tamaño normal, presentando una lesión hipodensa sin realce, de 17 mm. Glándulas suprarrenales levemente engrosadas. Riñones disminuidos de tamaño con múltiples áreas de adelgazamiento cortical, especialmente el izquierdo. Lesion litica de la escapula derecha y hueso iliaco derecho, con aumento de partes blandas asociado.

Impresión:
Masa de lóbulo superior izquierdo con dos nódulos satélites, asociada a adenopatía hiliar. Múltiples lesiones hepáticas con aspecto de implantes secundarios. Lesión ósea de la escápula derecha y hueso iliaco derecho, más probablemente implantes secundarios. Control de disección aórtica operada, dilatación de la aorta ascendente inmediatamente previo y posterior a la prótesis, sin cambios significativos con lo descrito en estudio previo. Pequeños nódulos pulmonares, estables, a derecha. Lesión quística de la cola del páncreas y lesión quística esplénica. Cicatrices parenquimatosas renales.